Tomografía computada de tórax
Hallazgos: Tronco de la arteria pulmonar de 23 mm de diámetro. No se observa trombos en sus ramas principales. Corazón de tamaño normal. Stent en arteria coronaria DA. No se observa disección aórtica torácica, hematoma parietales ni flap de disección. Placas de ateroma parcialmente calcificadas en aorta y origen de los que troncos supraaórticos, mayor en subclavia izquierda, sin estenosis significativa. Linfonodos mediastínicos de tamaño normal. Árbol traqueo-bronquial principal permeable. Bronquiectasias cilíndricas y bronquielectasias basales bilaterales. Pulmones bien insuflados, sin imágenes de condensación ni nódulos sospechosos. Imágenes intersticiales intralobulillares pulmonares bilaterales de predominio periférico, con gradiente craneocaudal, asociadas a algunas bronquiolectasias por tracción, sin panalización. Nódulo calcificado en segmento lateral de lóbulo superior derecho, benigno. Quiste pulmonar en lóbulo superior derecho de 5 mm. No se observa derrame pleural ni pericárdico. Esqueleto torácico sin lesiones traumáticas ni destructivas.
Impresión diagnóstica: Enfermedad pulmonar intersticial con fibrosis, con patrón de posible UIP. Ateromatosis aorto-coronaria y de troncos supraaórticos.